TC de tórax

Hallazgos:
Se logra adecuado contraste a nivel de arteria pulmonar y ramas segmentarias. No se observan defectos de llene sugerentes de trombos. Tronco de la arteria pulmonar de calibre normal, mide 23 mm a nivel de la bifurcación. Grandes vasos mediastínicos de trayecto y calibre normales. Cámaras cardiacas de tamaño normal, sin desviación de septo y con relación VD/VI menor a 1. Árbol tráqueo-bronquial principal permeable. No se observan imágenes de condensación. Pequeño nódulos centrolobulillares en el segmento superior del lóbulo inferior derecho, algunos con disposición de árbol en brote asociado a engrosamiento de paredes bronquiales y atelectasias subsegmentarias en la língula y el segmento basal posterior del lóbulo inferior izquierdo, asociadas a bronquiectasias por tracción, probablemente secuelares. Superficies pleurales y pericardio sin alteraciones. No se observa derrame pleural. Adenopatía hiliar izquierda de 10 mm. No se observan lesiones traumáticas ni destructiva del esqueleto torácico.

Impresión diagnóstica:
Examen sin evidencias de tromboembolismo pulmonar. Bronquiectasias en língula y segmento basal posterior del lóbulo inferior izquierdo secuelares asociado a nodulillos centrolobulillares y árbol en brote sugerentes de proceso inflamatorio infeccioso en evolución. Adenopatía hiliar izquierda, inespecífica.